Informe de TC de tórax
Hallazgos: Adecuado contraste de la arteria pulmonar, sin defectos de llene sugerentes de trombos. El tronco de la arteria pulmonar y la aorta se encuentran permeables y de calibre conservado. Corazón de tamaño conservado. Adenopatías mediastínicas paratraqueales superiores e inferiores bilaterales y subcarinales sin cambios. Tráquea y bronquios principales permeables, con algunas imágenes de secreciones en su lumen. Tubo endotraqueal con extremo aproximadamente a 2 cm de la carina. Persiste opacidad en vidrio esmerilado en el lóbulo superior izquierdo, con algunos focos de relleno alveolar peribronquiales sin variaciones significativas respecto a examen del 18 de Junio del 2013. Ha aparecido un foco de condensación que compromete gran parte del lóbulo inferior izquierdo y algunos focos de relleno alveolar peribronquiales en el lóbulo superior derecho. Incontables nódulos pulmonares bilaterales sin variaciones significativas. La colección aérea tabicada pleural derecha persiste, con leve disminución de volumen de los lóculos apicales y aumento de los lóculos inferiores. Tubo pleural derecho en la región anterior del espacio pleural. Se ha agregado neumomediastino y moderado enfisema subcutáneo en las partes blandas de la pared torácica superior, cervical y región braquial derecha. Catéter venoso yugular derecho con extremo en vena cava superior. Trayecto fistuloso aéreo de la pared torácica anterior derecha en la región mamaria de menor tamaño que en exámenes previos. Sonda enteral con extremo infradiafragmático.
Impresión: Examen sin evidencias de tromboembolismo pulmonar. Aparición de focos de condensación del lóbulo inferior izquierdo y de áreas de relleno alveolar pulmonares derechas. Neumomediastino y enfisema de partes blandas de la pared torácica no presente en exámenes previos Focos de vidrio esmerilado lóbulo superior izquierdo sin variaciones significativas. Colección hidroaérea pleural derecha sin variaciones significativas. Nódulos pulmonares bilaterales compatibles con implantes secundarios sin cambios.